INFORME DE TC DE TÓRAX

HALLAZGOS:
Moderado engrosamiento bronquial bilateral, mayor en los lóbulos inferiores, particularmente en el lado izquierdo. El lóbulo inferior izquierdo presenta atelectasia aspecto crónico, cicatricial, asociado a bronquiectasias cilíndricas y quísticas. También se observa leve dilatación bronquial en lóbulo inferior derecho y en la língula. Disminución de la densidad en el lóbulo inferior y de la vascularización periférica en este lóbulo y en menor magnitud en el lóbulo inferior y língula. Opacidades peribronquiales, nodulares mal delimitadas en los segmentos basales del lóbulo inferior derecho, língula y LII con aspecto de un compromiso inflamatorio- infeccioso. No se observan nódulos sospechosos. Quistes pulmonares a izquierda de hasta 18 mm. Superficies pleurales y pericardio sin alteraciones. Corazón de tamaño normal, con calcificaciones en arterias coronarias. Grandes vasos mediastínicos de calibre y trayecto conservado. Calcificaciones parietales en aorta y troncos supraaórticos. No se observa linfonodos hiliares ni mediastínicos mayores a 10 mm. Esqueleto torácico sin lesiones destructivas.

IMPRESIÓN DIAGNÓSTICA:
Atelectasia de aspecto crónico - cicatricial en el lóbulo inferior izquierdo. Bronquiectasias basales bilaterales, mayores en el lado izquierdo. Opacidades nodulares peribronquiales basales compatibles con un compromiso infeccioso. Ateromatosis cálcica aortica, vasos supraaorticos y arterias coronarias.